TC DE TÓRAX

HALLAZGOS:
Examen técnicamente adecuado, con buena opacificación de la arteria pulmonar y sus ramas. Dudoso defecto de en rama para los segmentos basales izquierdos. Tronco de la arteria pulmonar de 28 mm de diámetro. Corazón de tamaño conservado, con relación VD/VI < 1. Pequeña cantidad líquido pericárdico. Grandes vasos mediastínicos de calibre normal, con ateromatosis calcificada aórtica, carotídea y elongación de vasos supraaórticos. No se observan linfonodos mediastínicos aumentados de tamaño. No se observa neumotórax ni derrame pleural. Tráquea y bronquios principales permeables. Artefacto de movimiento que limita la atenuación del parénquima. Bronquiectasias en base izquierda y el lóbulo superior izquierdo, con algunas impactaciones mucosas y engrosamiento de las paredes bronquiales, asociado a algunas imágenes micronodulares y opacidades lineales periféricas y bibasales, y opacidad difusa en vidrio esmerilado bibasal. No se observa imagen de condensación ni nódulos mayores de 5 mm. Bandas parenquimatosas de aspecto cicatricial en lóbulo superior e izquierdo. Extenso enfisema bilateral de predominio en lóbulos superiores. Atelectasias subsegmentarias bilaterales de predominio basal. Lesión esclerótica de en el extremo medial de la clavícula izquierda y en la octava costilla derecha. Fractura por aplastamiento de vértebra dorsal inferior y lumbar. Lóbulo tiroideo izquierdo aumentado de tamaño con extensión intratorácica. Aerobilia.

IMPRESIÓN:
Dudoso defecto de llene en rama de arteria pulmonar para los segmentos basales izquierdos que podría corresponder a un trombo o a un artefacto de flujo. No se observan signos de sobrecarga derecha. Bronquiectasias izquierdas, con algunos signos de bronquiolitis. Opacidad difusa en vidrio esmerilado bibasal, inespecífica.